Informe de TC de tórax
Hallazgos: Se logra adecuado contraste a nivel de arteria pulmonar y ramas segmentarias. Defectos de llene compatibles con trombos en rama paral el lóbulo superior derecho y sus ramas segmentaria, ramas para el segmento lateral y medial del lóbulo medio, rama interlobar derecha y ramas para el segmento basal posterior, anterior y lateral. A izquierda se observa compromiso de rama paral el lóbulo superior, rama para el segmento lingular y ramas para segmentos basales posterior y lateral. Arteria pulmonar a nivel de la bifurcación de calibre normal, mide 23 mm. Cámaras cardiacas de tamaño normal, sin desviación de septo y con relación VD/VI menor a 1. Árbol tráqueo-bronquial principal permeable. Grandes vasos mediastínicos de trayecto y calibre normal. Pequeñas áreas de condensación periférica en región basal derecha. No se observa derrame pleural. No se observa linfonodos mediastínicos aumentados de tamaño.
Impresión: Tromboembolismo pulmonar bilateral según lo descrito sin signos de sobrecarga ventricular derecha. Pequeñas áreas de condensación periférica en región basal derecha.